Informe de TC de tórax

Antecedentes clínicos:
Traumatismo de alta energía. Policontuso. Obs contusión pulmonar.

Descripción de hallazgos:
Tráquea y bronquios permeables, de calibre conservado. Foco de condensación que comprometen los segmentos basal lateral y segmento superior del lóbulo inferior izquierdo, rodeado por aumento atenuación en vidrio esmerilado y con atelectasia basal. En dos de estos focos de condensación se observan pequeñas imágenes aéreas, no mayores de 5 mm. En el lóbulo superior izquierdo se observa aumento atenuación en vidrio esmerilado, extendido en superficie y algunas áreas con distribución lobulillar. Leve derrame pleural izquierdo con densidad en rango líquido. No se identifica neumotórax. Bandas atelectásicas basales posteriores derechas. Aorta torácica y arteria pulmonar de calibre conservado. Corazón de tamaño normal. Disminución de la densidad las cámaras cardíacas, lo que sugiere algún grado de anemia. No se observan colecciones o hematoma mediastínico. No se observan rasgos de fractura. Hallazgos. Hallazgos compatibles con contusión pulmonar izquierda con pequeños focos de laceración en el lóbulo inferior. Leve derrame pleural izquierdo.